TC de tórax

Hallazgos:
Nódulos sólidos de 6 mm en el segmento superior del LID (imagen 161/333) y otro de 3 mm en el segmento basal lateral del mismo lóbulo (imagen 188). Nódulo solido de 6 mm en el segmento basal posterior del LII (imagen 201). Patrón de mosaico del parénquima pulmonar, de predominio en los segmentos basales, que se exacerba al adquirir en espiración, lo que indica atrapamiento aéreo. No se observa panalización. Finas bandas atelectásicas subsegmentarias hacia los segmentos basales posteriores, língula y segmentos anteriores de ambos lóbulos superiores. No se observan imágenes de condensación ni neumotórax. Superficies pleurales y pericardio sin alteraciones. Corazón de tamaño normal. El tronco de arteria pulmonar tiene un diámetro de 33 mm. La aorta torácica de calibre normal. Placas de ateroma calcificadas en el arco aórtico y arterias coronarias. No se observan linfonodos mediastínicos aumentados de tamaño. Esqueleto torácico sin lesiones infiltrativas. Incidentalmente se observan calcificaciones pequeñas en el lumen de la vesícula biliar.

Impresión:
Signos de hipertensión pulmonar. Nódulos pulmonares de naturaleza indeterminada. Alteración difusa de la vía aérea, caracterizada por atrapamiento aéreo de predominio en bases pulmonares, y que pudiera ser secundario a colagenopatia. Ateromatosis aorto-coronaria. Pequeñas imágenes calcificadas en el lumen vesicular que puede reflejar cálculos, se sugiere valoración dirigida con ultrasonido.